Tomografía computada de tórax
Descripción de hallazgos: Árbol tráqueo-bronquial principal permeable. Opacidades reticulares intralobulillares, bronquiectasias por tracción y áreas de panalización de predominio cortical-basal, que han aumentado al comparar con estudios previos. Opacidad difusa bilateral en vidrio esmerilado. Grandes vasos mediastínicos de trayecto y calibre normal. Calcificaciones parietales aórticas. Extenso enfisema centrolobulillar y paraseptal de predominio en lóbulos superiores. No se observa derrame pleural. Linfonodos mediastínicos aumentados de tamaño de hasta 12 mm. Corazón de tamaño normal.
Impresión: Enfermedad pulmonar difusa con abundante fibrosis, que ha aumentado al comparar con estudios previos. Enfisema pulmonar estable. Adenopatías mediastínicas